TC de tórax
Hallazgos: Con la administración de medio contraste se observa realce del nódulo pulmonar dominante del lóbulo superior derecho, con anillo periférico de mayor refuerzo. No se observa cambios en el resto del examen con respecto a tomografia del día de ayer.
Impresión: Nódulo pulmonar sólido con refuerzo en anillo.